DESCRIPCIÓN DE HALLAZGOS: Tráquea y bronquios fuentes permeables, de calibre normal. Algunas imágenes de impactación mucosa bronquial. Dilatación del esófago torácico. Banda atelectásica en el lóbulo inferior izquierdo. No se identifica condensación, derrame pleural, nódulos ni neumotórax. No se observan linfonodos mediastínicos mayores de 10 mm. Corazón de tamaño normal. Sin derrame pericárdico. Tronco de la arteria pulmonar de calibre normal. Aorta de calibre y trayecto normal. Ateromatosis calcificada en aorta y vasos coronarios. Tronco común para la arteria braquiocefálica y carótida común izquierda. Pequeña hernia hiatal. Nefrolitiasis bilateral.
IMPRESIÓN: Sin evidencia de enfermedad pulmonar difusa. Dilatación del esófago torácico. Ateromatosis aortocoronaria. Hernia hiatal.